Hallazgos:
Aorta torácica permeable y de calibre normal. Tronco de la arteria pulmonar de calibre normal, mide 26 mm. No se observan defectos de llene en ramas arteriales pulmonares centrales ni lobares sugerentes de trombos. Cámaras cardiacas de tamaño normal, sin desviación de septo y con relación VD/VI menor a 1. Leve derrame pericárdico. Linfonodos mediastínicos de tamaño normal. Árbol tráqueo-bronquial principal permeable. Atelectasias subsegmentarias en lóbulos inferiores y pequeñas áreas de relleno alveolar hacia su periferia. Algunos nódulos pulmonares bilaterales menores de 4 mm. No se observa derrame pleural ni neumotórax. Imagen quística renal izquierda de 31 mm.

Impresión diagnóstica:
Leve derrame pericárdico. Atelectasias subsegmentarias y pequeños focos de relleno alveolar en lóbulos inferiores.